TC de tórax

Hallazgos:
Se logra adecuado contraste a nivel de arteria pulmonar y ramas segmentarias. No se observan defectos de llene sugerentes de trombos en las ramas pulmonares principales o segmentarias. Arteria pulmonar a nivel de la bifurcación de calibre normal. Restantes grandes vasos mediastínicos de trayecto y calibre normal. Cámaras cardiacas de tamaño normal, sin desviación de septo y con relación VD/VI menor a 1. Árbol tráqueo-bronquial principal permeable. Tenues focos parcheados de discretos nódulos centrolobulillares predominantemente en língula y base derecha. No se identifican focos de condensación ni nódulos de aspecto sospechoso. No se observa derrame pleural ni pericárdico. Linfonodos mediastínicos de tamaño dentro de límites normales. Lesión lipomatosa de 37 mm en el espesor del pectoral mayor derecho.

Impresión diagnóstica:
Examen negativo para tromboembolismo pulmonar. Tenues focos parcheadas de bronquiolitis en língula y base pulmonar derecha. Lesión de estirpe lipomatosa en el espesor del pectoral mayor derecho.